Descripción de hallazgos: Examen limitado por artefacto por movimiento respiratorio y cardíaco y adquisición en espiración. Adecuado contraste de la arteria pulmonar y sus ramas. No se observa defectos de llene sugerentes de trombos. Tronco de la arteria pulmonar de calibre normal. Corazón levemente aumentado tamaño a expensas de la aurícula izquierda, relación VD/VI menor de 1. Aumento de grosor de las paredes de VI. Calcificaciones en arterias coronarias. Aorta torácica permeable de calibre conservado, con placas de ateroma parcialmente calcificadas parietales, así como en los troncos supraaórticos. No se observa adenopatías mediastínicas. No se observa derrame pleural. Vía aérea principal permeable. Atelectasia completa del lóbulo medio y atelectasias subsegmentarias en língula y lóbulos inferiores. No se observa focos de condensación ni nódulos sospechosos. Esqueleto torácico sin lesiones destructivas.
Impresión diagnóstica: Sin evidencia de tromboembolismo pulmonar. Atelectasia completa del lóbulo medio. Hipertrofia ventricular izquierda. Ateromatosis aortocoronaria.